Informe de TC de tórax
Hallazgos: Imagen sugerente de tapon mucoso ocluyendo el bronquio del lóbulo inferior izquierdo Condensación y atelectasia global de este lóbulo. Derrame pleural bilateral de leve a moderada cuantía. Tubo endotraqueal en posición adecuada. Catéter yugular izquierdo con su extremo en vena cava superior. Línea venosa subclavia izquierda en vena cava superior. Catéter de arteria pulmonar avanzada a rama intrapulmonar segmentaria en lóbulo medio.